Informe de TC de tórax

Antecedentes clínicos de tumor hepático. Se cuenta con examen de 2014. Hallazgos. Tráquea y bronquios permeables. Secreciones traqueobronquiales y engrosamiento difuso de las paredes bronquiales. No se identifica lesiones nodulares pulmonares ni áreas de condensación. Bandas atelectásicas bibasales y bandas parenquimatosas arciformes periféricas en los lóbulos inferiores. No se observa derrame pleural. Corazón de tamaño conservado, con electrodo de marcapasos bicameral en posición de orejuela derecha y ápex ventricular derecho. No hay evidencias de derrame pericárdico. Arteria pulmonar de calibre normal, mide 25 mm. Aorta de calibre normal, con placas de ateroma parcialmente calcificadas.. Tronco vasculares supraaórticos elongados. No se identifica adenopatías en mediastino. Hernia del hiato por deslizamiento. No se identifican lesiones óseas destructivas.

Impresión diagnóstica:
Examen sin evidencias de diseminación al tórax por su enfermedad de base. Ateromatosis aórtica. Hernia hiatal.